Hallazgos: Vía aérea principal permeable. Engrosamiento de las paredes bronquiales y leve dilatación bronquial difusa. No se observa condensaciones ni nódulos pulmonares sospechosos. Cambios fibróticos periosteofíticos en la región medial del lóbulo inferior derecho. No se observa derrame pleural. Grandes vasos mediastínicos de calibre conservado. Calcificaciones parietales aórticas y en troncos supraaórticos. Corazón de tamaño normal. No se observa derrame pericárdico. Linfonodos mediastínicos menores de 10 mm. Cambios degenerativos vertebrales, con leve disminución de altura de cuerpos vertebrales dorsales inferiores. No se observa lesiones óseas destructivas. Secuelas traumáticas en arcos costales anteriores.
Impresión diagnóstica: Sin evidencias de diseminación secundaria. Ateromatosis aórtica. Bronquiectasias bilaterales.